Tomografía computada de tórax

Descripción de hallazgos:
Tráquea y bronquios principales permeables. No se observa focos de condensación ni nódulos pulmonares sospechosos. No se identifica derrame pleural ni pericárdico. Corazón de tamaño normal. Calcificaciones coronarias. Grandes vasos hiliares y mediastínicos sin alteraciones. El tronco de la arteria pulmonar mide 23 mm de diámetro. Los linfonodos mediastínicos son de menor tamaño que en estudio previo. También han disminuido significativamente de tamaño las adenopatías cervicales posteriores, retropectorales, supraclaviculares y axilares bilaterales; ninguna de ellas sobrepasa los 10 mm de diámetro menor. No se observa lesiones óseas traumáticas ni destructivas. Reservorio de quimioterapia en el plano subcutáneo de la región pectoral derecha con extremo distal del catéter insinuado en la aurícula derecha. Pequeña hernia diafragmática posterior derecha con contenido adiposo.

Impresión:
Control macroglobulinemia de Waldenstrom con resolución de las adenopatías multicompartimentales descritas en examen previo. Ateromatosis coronaria.